TC de tórax
Hallazgos: Árbol traqueo-bronquial principal permeable. No se observan sin imágenes de condensación ni nódulos sospechosos. Atelectasias subsegmentarias bibasales. Opacidades reticulares basales derechas en relación a osteofitos dorsales. Superficies pleurales y pericardio sin alteraciones. Hipertrofia ventricular izquierda. Calcificación de la válvula aórtica. Ateromatosis coronaria. Grandes vasos mediastínicos de trayecto y calibre normales. Ateromatosis calcificada de la aorta, arco aórtico y vasos supraaórticos. No se observan linfonodos mediastínicos aumentados de tamaño. Osteopenia difusa. Espondilosis dorsal. No se observan lesiones óseas de aspecto agresivo.
Impresión: Examen sin hallazgos sugerentes de neumonía por COVID. Atelectasias subsegmentaria bibasales. Moderada ateromatosis aortocoronaria y de los vasos supraaórticos. Hipertrofia Ventricular izquierda. Esclerosis cálcica de la válvula aórtica. Osteopenia difusa.